INFORME DE TC DE TÓRAX
HALLAZGOS: Adecuada opacificación de la arteria pulmonar y sus ramas. No se observan defectos de llene en el árbol arterial pulmonar compatibles con trombos. Tronco de la arteria pulmonar de 23 mm de diámetro. Arterias bronquiales de calibre conservado. Cámaras cardiacas de tamaño conservado, con relación VD/VI < 1. Grandes vasos mediastínicos sin alteraciones. Adenopatías paratraqueales inferiores bilaterales de hasta 14 mm. Moderado derrame pleural bilateral, mayor a derecha. Pericardio sin alteraciones. Corazón de tamaño normal. Árbol traqueo-bronquial principal permeable. No se identifica imágenes de condensación ni nódulos sospechosos. Atelectasias pasivas bibasales. Esqueleto torácico sin lesiones. Clips quirúrgicos en el lecho vesicular.
IMPRESIÓN: Examen sin evidencias de tromboembolismo pulmonar. Moderado derrame pleural bilateral, mayor derecha y atelectasias pasivas bibasales. Adenopatías mediastínicas, de carácter indeterminado.